Tomografía computada de tórax

Descripción de hallazgos:
Árbol traqueo bronquial principal permeable, con algunas secreciones en el lumen. Leve engrosamiento de las paredes bronquiales bilateral. En estudio en espiración se observa una disminución en el calibre de la tráquea aproximado de un 30% y de un 50% de los bronquios fuentes, medido a nivel de su origen. No se observan focos de condensación. Moderado enfisema paraseptal y centrolobulillar en ambos campos pulmonares. Banda atelectásica lingular. Tenue aumento de la densidad pulmonar periférica, mayor en el lóbulo inferior derecho, asociada a bronquiolectasias por tracción aisladas, inespecíficas. Nódulo pulmonar periférico de 5 mm en el segmento lateral del lóbulo medio y otros pequeños nódulos menores de 4 mm bilaterales. No se observa derrame pleural ni neumotórax. Grandes vasos mediastínicos de trayecto normal, con extensa placas ateromatosas parcialmente calcificadas en aorta y troncos supraaórticos. Dilatación de aorta ascendente hasta 41 mm. Dilatación focal de aorta descendente sacular, alcanzando un diámetrro transverso de hasta 35 mm, asociado a un trombo hipodenso periférico parcialmente calcificado. Corazón de tamaño normal. Leve derrame pericárdico. Calcificaciones en arterias coronarias. Linfonodos mediastínicos menores de 10 mm.

Impresión diagnóstica:
Moderado enfisema pulmonar. No hay evidencias de traqueomalacia. Nódulos pulmonares bilaterales de naturaleza indeterminada. Dilatación de aorta ascendente y descendente según lo descrito. Extensa ateromatosis cálcica de la aorta, vasos supraaórticos y arterias coronarias. Leve derrame pericárdico.